INFORME DE TC DE TÓRAX

DESCRIPCIÓN DE HALLAZGOS:
Vía aérea principal permeable. No se observa focos de condensación ni nódulos pulmonares sospechosos. Nódulo calcificado lingular, benigno. Bandas atelectásicas bibasales. No se observa derrame pleural. Grandes vasos mediastínicos permeables y de calibre conservado. Placas de ateroma calcificadas parietales aórticas. Corazón de tamaño normal, no se observa derrame pericárdico. Pequeñas calcificaciones coronarias. Linfonodos mediastínicos de tamaño normal, algunos linfonodos hiliares izquierdos calcificados. Esqueleto torácico sin lesiones traumáticas o infiltrativas.

IMPRESIÓN:
Ateromatosis aortocoronaria.